TOMOGRAFÍA COMPUTADA DE TÓRAX
HALLAZGOS: Examen limitado por artefacto de movimiento, mayor hacia las bases. Árbol traqueo-bronquial principal permeable. Múltiples opacidades parenquimatosas en vidrio esmerilado, periféricas, en todos los lóbulos pulmonares, asociado a algunos focos de condensación y bandas parenquimatosas mayor ambas bases. No se observa derrame pleural. Corazón de tamaño normal. Superficie pericárdica sin alteraciones. Grandes vasos mediastínicos de calibre conservados. No se observan linfonodos mediastínicos ni axilares aumentados de tamaño. En el esqueleto torácico no se observan lesiones óseas destructivas. Mínima espondilosis dorsal.
IMPRESIÓN DIAGNÓSTICA: Neumonía multifocal, con hallazgos altamente sospechosos de neumonía por COVID 19.